Tomografía computada de tórax

Hallazgos:
Tráquea y bronquios principales permeables. Parénquima pulmonar sin focos de condensación ni nódulos sospechosos. No se observa derrame pleural. Arteria carótida común izquierda nace de tronco arterial braquiocefálico, como variante anatómica. Resto de grandes vasos de calibre y trayecto normal. Ateromatosis cálcica de la aorta. No se observan linfonodos hiliares o mediastínicos aumentados de tamaño. Corazón de tamaño normal. Líquido pericárdico laminar. Estructuras óseas visibles sin lesiones traumáticas. Osteofitos y signos de osteocondrosis en segmentos dorsales medios. Nódulos redondeados de hasta 15 mm en el tejido celular subcutáneo del cuadrante superior interno mamario izquierdo, de mayor tamaño respecto a estudio previo.

Impresión diagnóstica:
Ateromatosis aórtica leve. Nódulo mamario izquierdo, se sugiere estudio dirigido.